Tomografía computada de tórax
Descripción de hallazgos: Examen técnicamente adecuado, con buena opacificación de la arteria pulmonar y sus ramas.Pulmones hipoinsuflados. No se observan defectos de llene en el árbol arterial pulmonar compatibles con trombos. Tronco de la arteria pulmonar de 26 mm de diámetro. Cámaras cardíacas de tamaño conservado, con relación VD/VI < 1. Grandes vasos mediastínicos sin alteraciones. No se observan linfonodos mediastínicos aumentado de tamaño. No se observa derrame pleural ni pericárdico. Árbol traqueobronquial principal permeable. Opacidades en vidrio esmerilado parcialmente confluente en porción declive de ambos lóbulos inferiores, asociados a atelectasias subsegmentarias. No se observan nódulos de aspecto sospechoso. Esqueleto torácico sin lesiones traumáticas ni infiltrativas. Esplanomegalia.
Impresión: Examen sin evidencia de tromboembolismo pulmonar. Áreas parcheadas de vidrio esmerilado parcialmente confluentes, que podrian corresponder a opacidades atelectásicas y menos probablemente a fenómenos de relleno alveolar.